Tomografía computada de tórax

Antecedentes:
Síndrome febril.

Hallazgos:
Vía aérea principal permeable. No se observa condensaciones ni nódulos sospechosos, tampoco derrame pleural. Pequeño nódulo de 3 mm en el segmento lateral del lóbulo medio. Grandes vasos mediastínicos permeables y de calibre normal. Placas de ateroma no calcificadas parietales en aorta descendente. Corazón de tamaño normal, no se observa derrame pericárdico. Presencia de tejido tímico en mediastino anterior, con aspecto de hiperplasia. No se observa adenopatías según criterio de tamaño. Sin lesiones óseas de carácter agresivo. Leve aumento de tamaño difuso de la glándula tiroides.

Impresión:
Bocio difuso.